Informe de TC de tórax

Hallazgos:
Árbol tráqueobronquial principal permeable. Se mantienen los nódulos en el lóbulo medio descritas en examen previo, sin cambios, y los cambios post pleurodesis a izquierda, asociado a leve derrame pleural y algunas calcificaciones en la pleura visceral y parietal basal izquierda. Atelectasias subsegmentarias basales izquierdas. Han aparecido opacidades nodulares peribronquiales en vidrio esmerilado y relleno alveolar, en los lóbulos superiores, mayor a derecha. Han aumentado de tamaño dos linfonodos hiliares y un ganglio paratraqueal superior derecho, el mayor de ellos de 16 mm. Grandes vasos mediastínicos sin alteraciones y corazón sin cambios. Laminar cantidad de líquido pericárdico. Sonda enteral avanzada hasta estómago. Cambios degenerativos en la columna dorsal y en articulaciones costocondrales. No se observa lesiones óseas traumáticas ni destructivas. Tiroides pequeña. Catéter venoso central yugular derecho con extremo distal en vena cava superior.

Impresión:
Pequeñas opacidades peribronquiales en lóbulos superiores, con mayor probabilidad de origen inflamatorio- infeccioso. Adenopatías hiliares derechas y paratraqueal, posiblemente reactivas. Leve derrame pleural izquierdo asociado a cambios post pleurodesis. Nódulos pulmonares en lóbulo medio sin cambios. Leve derrame pericárdico.